Hallazgos:
Examen técnicamente adecuado, con buena opacificación de la arteria pulmonar y sus ramas. No se observan defectos de llene en el árbol arterial pulmonar compatibles con trombos. Tronco de la arteria pulmonar de 26 mm de diámetro. Cámaras cardiacas de tamaño conservado, con relación VD/VI < 1. No se observa derrame pericárdico. Grandes vasos mediastínicos de trayecto y calibre normales. Adenopatías paratraqueal superior derecha y subcarinal de 12 mm. Leve derrame pleural bilateral, no presente en estudio previo. Árbol traqueo-bronquial principal permeable. Considerable aumento de la extensión y la densidad de las opacidades pulmonares, actualmente prácticamente difusas a con densidad predominantemente vidrio esmerilado y pequeños focos de consolidación, asociadas a leve engrosamiento septal. Esqueleto torácico sin lesiones traumáticas ni infiltrativas evidentes. Hernia hiatal por deslizamiento, con ascenso del cardias y tejido adiposo, sin signos de complicación.

Impresión:
Examen sin evidencias de tromboembolismo pulmonar. Aumento de la extensión y la densidad de las opacidades pulmonares, prácticamente difusas. Leve derrame pleural bilateral.